Hallazgos:
Árbol tráqueo bronquial principal permeable. Pulmones adecuadamente insuflados sin imágenes de condensación ni nódulos. En las regiones dependientes de los segmentos basales posteriores y superiores de los lóbulos inferiores se observa atelectasia pasiva que resuelve en el estudio en prono, y algunas líneas subpleurales. Se además enfisema paraseptal leve principalmente en el segmento apical derecho y para mediastínico. Escasos focos mal delimitados en vidrio esmerilado. Atelectasias subsegmentarias basales posteriores de lóbulos inferiores bilaterales. Superficies pleurales y pericardio sin alteraciones. Corazón de tamaño normal. Grandes vasos mediastínicos de trayecto y calibre normales. Placas de ateromas de la pared aórtica. Incidentalmente se ve un foramen oval permeable. No se observan linfonodos mediastínicos aumentados de tamaño. Esqueleto torácico sin alteraciones.

Impresión:
Examen negativo para diseminación de primario conocido. Enfisema leve. Ateromatosis aórtica. Foramen oval permeable.